Tomografía computada de tórax

Descripción de hallazgos:
Adecuada opacificación de la arteria pulmonar y de sus ramas principales, no identificando defectos de llene compatibles con tromboembolismo pulmonar. Corazón de tamaño normal, con adecuada relación de las cámaras ventriculares. Calcificaciones en vasos coronarios. Tronco de la arteria pulmonar de calibre normal, mide 24 mm. Aorta torácica a nivel conservado, sin alteraciones parietales significativas. Elongación de troncos vasculares supraaórticos. Vía aérea de la principal permeable. Tráquea y bronquios de calibre conservado. Opacidades en vidrio esmerilado predominantemente periféricos e imágenes de condensación periféricos y peribronquiales en todos los lóbulos, muchos de ellos en bandas y con cierto respeto subpleural. Se asocia disminución del volumen pulmonar, esto último siendo más evidente hacia los lóbulos inferiores. Superficies pleurales y pericardio sin alteraciones. No identifico adenopatías mediastínicas. Algunos linfonodos hiliares bilaterales miden hasta 10 mm. Esqueleto torácico sin lesiones agresivas evidentes. Cambios degenerativos en columna dorsal y un foco de enostosis en un cuerpo vertebral.

Impresión:
Estudio negativo para tromboembolismo pulmonar. Hallazgos compatibles con neumonía covid19 conocida. Ateromatosis coronaria.